INFORME DE TC DE TÓRAX
HALLAZGOS: Vía aérea principal permeable Derrame pleural bilateral leve, con atelectasia parcial de los lóbulos inferiores y atelectasia del segmento posterior del lóbulo superior derecho. Disminución del área de relleno alveolar y atelectasia en el segmento posterior del lóbulo superior derecho. Área mal definida de vidrio esmerilado en segmento anterior de lóbulo superior izquierdo, no presente estudio. Han aparecido nódulos pulmonares subsólidos en vidrio esmerilado de 16 y 11 mm en el lóbulo superior derecho Leve enfisema paraseptal, estable Grandes vasos mediastínicos con aumento de calibre del tronco arteria pulmonar, mide 31 mm y calcificaciones en la pared de la aorta. Corazón de tamaño normal. Calcificaciones coronarias, no se observa derrame pericárdico. Linfonodos cervicales inferiores izquierdos levemente aumentados de tamaño. No se observa adenopatías mediastínicas. Hernia hiatal con ascenso gástrico al tórax, el cual se encuentra rotado en sentido organoaxial. Sin lesiones óseas de carácter agresivo.
IMPRESIÓN: Derrame pleural bilateral leve. Atelectasias bilaterales. Nódulos pulmonares en vidrio esmerilado en el lóbulo superior derecho, inespecíficos. Dilatación de la arteria pulmonar. Ateromatosis aortocoronaria. Hernia hiatal, según lo descrito.